Hallazgos:
Tráquea y bronquios permeables y de calibre conservado. Enfisema pulmonar asociado a bulas en el ápice derecho. Condensación subpleural del lóbulo medio y en gran parte del lóbulo inferior derecho. Al comparar con estudio previo, ha disminuído el derrame pleural derecho, persiste la condensación sin variaciones significativas del lóbulo inferior. En el hemitórax izquierdo, ya no se observa derrame pleural, sólo condensación subpleural en el segmento posterior y lateral. Corazón de tamaño normal. Leve derrame pericárdico. Ateromatosis aórtica. No se observan colecciones mediastínicas. Linfonodos mediastínicos numerosos, levemente prominentes. Ha disminuído significativamente el enfisema subcutáneo. No se observan colecciones de la pared torácica. Suturas metálicas esternales.

Impresión:
Disminución del derrame pleural derecho y regresión del derrame izquierdo. Condensación en el lóbulo inferior derecho y la base del lóbulo medio. Condensación subpleural basal posterior izquierda, de aspecto atelectásico. Leve derrame pericárdico. Disminución del enfisema subcutáneo.